INFORME DE TC DE TÓRAX

HALLAZGOS:
Examen técnicamente adecuado, con buena opacificación de la arteria pulmonar y sus ramas. No se observan defectos de llene en el árbol arterial pulmonar compatibles con trombos. Tronco de la arteria pulmonar de 24 mm de diámetro. Cámaras cardiacas de tamaño conservado, con relación VD/VI < 1. Grandes vasos mediastínicos sin alteraciones. No se observan linfonodos mediastínicos aumentados de tamaño. Superficies pleurales y pericardio sin alteraciones. Árbol traqueo-bronquial principal permeable. Opacidades nodulares en vidrio esmerilado en lóbulo superior derecho, lóbulo medio y segmento apical del lóbulo inferior derecho. Foco de condensación en el segmento basal ántero medial izquierdo. Esqueleto torácico sin lesiones traumáticas ni infiltrativas evidentes. Esteatosis hepática difusa como hallazgo incidental.

IMPRESIÓN:
Examen sin evidencias de tromboembolismo pulmonar. Opacidades en vidrio esmerilado derechas y foco de relleno alveolar basal izquierdo, de probable origen inflamatorio - infeccioso.